TC de tórax
Hallazgos: Árbol traqueo bronquial principal permeable. Parénquima pulmonar sin imágenes de condensación ni nódulos mayores a 3 mm. Imagen aislada de enfisema centrolobulillar en el lóbulo superior izquierdo. Aumento de volumen de las cámaras cardíacas en especial ventrículo izquierdo. Prótesis valvular tricuspidea. Electrodos epicárdicos con extremos distales en el ápice cardiaco. No se observa derrame pericárdico. Grandes vasos mediastínicos de trayecto y calibre normales. Calcificaciones parietales aisladas en el cayado aórtico y arterias coronarias. Linfonodos paratraqueales inferiores derechos, hiliares izquierdos, subaórticos, todos menores de 10 mm. No se observa derrame pleural. Esqueleto torácico con cambios post quirúrgicos en relación a esternotomía antigua, con suturas metálicas continuas. No se observan lesiones óseas destructivas.
Impresión: Cardiomegalia. Leve ateromatosis calcificada del cayado aórtico y ramas coronarias.